Informe de TC de tórax
Descripción de hallazgos: Vía aérea principal permeable. Traqueostomia in situ. Ascenso del hemidiafragma derecho. Persisten condensación y atelectasia en el lóbulo inferior y medio derecho. Aparece vidrio esmerilado difuso en ambos lóbulos superiores mayor a derecha, posiblemente hipoventilatorio. Disminución de derrame pleural izquierdo. No se observa neumotórax. Grandes vasos mediastínicos de trayecto conservado. Aumento de calibre de la arteria pulmonar, mide 31 mm a nivel del tronco. Corazón de tamaño conservado. Linfonodos mediastínicos de tamaño normal. Sondas enterales con extremo infradiafragmáticos.
Impresión: Condensación y atelectasia en el lóbulo inferior y medio derecho sin cambios al comparar con examen previo. Disminución del derrame pleural izquierdo y atelectasia pasiva inferior izquierda. Ascenso del hemidiafragma derecho. Cambios inflamatorios-infecciosos en ambos lóbulos superiores. Aumento de calibre del tronco de la arteria pulmonar.